Informe de TC de tórax

Hallazgos:
Vía aérea principal permeable, de paredes algo engrosadas. Leve enfisema pulmonar paraseptal y centrolobulillar. No se observa focos de condensación ni nódulos pulmonares mayores de 5 mm. Grandes vasos mediastínicos permeables y de calibre conservado. Algunas placas ateromatosas aórticas de predominio hipodenso. Corazón de tamaño conservado. No se observa derrame pericárdico. Glándula tiroides de densidad heterogénea. Linfonodos prevasculares de hasta 8 mm. Adenopatía en cadena mamaria interna derecha de 11 mm (imagen 116,serie 2). Leve derrame pleural derecho y laminar izquierdo. Esqueleto torácico sin lesiones de tipo infiltrativo.

Impresión:
Adenopatía mamaria interna derecha. Leve derrame pleural derecho y laminar izquierdo. Leve enfisema pulmonar. Ateromatosis aórtica.